Tomografía computada de tórax

Hallazgos:
Árbol tráqueo-bronquial principal permeable, con engrosamiento y calcificación de su pared. Múltiples opacidades en vidrio esmerilado en forma bilateral de distribución peribroncovascular y periférico, algunos con patrón en “ empedrado”, de mayor cuantía en lóbulo superior derecho. Superficies pleurales y pericardio sin alteraciones. Nódulo sólido en el segmento basal anteromedial del lóbulo inferior izquierdo (imagen 108), mide 7 mm de diámetro mayor. Segundo nódulo parcialmente calcificado, de 4 mm de diámetro en el segmento superior del lóbulo inferior derecho (imagen 79). Vasos mediastínicos de calibre normal. Múltiples calcificaciones de la aorta y troncos supraaórticos. Calcificaciones coronarias. Válvula aórtica calcificada. No observo linfonodos mediastínicos aumentados de tamaño. Corazón de tamaño normal. No observo lesiones óseas ni destructivas. Aumento de tamaño de la glándula tiroides a expensas del lóbulo izquierdo.

Impresión:
Opacidades en vidrio esmerilado bilaterales que pueden estar en el contexto de enfermedad inflamatoria - infecciosa. Pequeños nódulos pulmonares bilaterales de naturaleza indeterminada. Ateromatosis aórtica, coronaria y de vasos supraaórticos. Bocio.